Descripción de hallazgos: Vía aérea principal permeable. No se observa focos de condensación ni nódulos pulmonares mayores de 4 mm. Pequeño nódulo paracisural derecho de 2 mm, sin cambios, de aspecto no agresivo. Tenue opacidad en vidrio esmerilado periférica en el segmento anterior de lóbulo superior izquierdo, inespecífica, presente en examen previo. No se observa derrame pleural. Grandes vasos mediastínicos permeables y de calibre conservado. Aumento de tamaño relativo del VD. Calcificaciones coronarias. Mínima cantidad de líquido pericárdico. Linfonodos mediastínicos de tamaño normal. Esqueleto torácico sin lesiones destructivas.
Impresión: Sin evidencias de diseminación secundaria. Opacidad en vidrio esmerilado persistente en el lóbulo superior izquierdo, inespecífica. Leve dilatación ventricular derecha.